TC DE TÓRAX

DESCRIPCIÓN DE HALLAZGOS:
Tráquea y bronquios principales permeables. Moderado a severo enfisema centrolobulillar y paraseptal de predominio en lóbulos superiores. Nódulo de 5 mm en el segmento anterior del lóbulo inferior derecho (imagen 90), sin cambios en comparación a examen previo. Superficies pleurales y pericardio sin alteraciones. Corazón de tamaño normal, con relación VD/VI <1. Grandes vasos mediastínicos de calibre y trayecto conservado. Placas ateromatosas en el arco aórtico y aorta descendente. Se observa defectos de llene en ramas arteriales pulmonares para ambos segmentos basales laterales, compatibles con trombos. Adenopatía paratraqueal derecha de 8 mm (imagen 42), previamente medía 14 mm. Adenopatía paratraqueal derecha de 5 mm (imagen 54), previamente medía 10 mm. Adenopatía paratraqueal derecha de 8 mm (imagen 59), previamente medía 16 mm. No se observa lesiones óseas destructivas.

IMPRESIÓN:
Hallazgos compatibles con tromboembolismo pulmonar agudo, sin signos de sobrecarga derecha. Control de neoplasia diseminada con implantes nodales en el mediastino de menor tamaño que en examen previo. Moderado a severo enfisema pulmonar. Ateromatosis de la aorta torácica.